Tomografía computada de tórax
Hallazgos: Vía aérea principal permeable. No se observa focos de condensación. Leve engrosamiento septal liso en lóbulos inferiores. Nódulo sólido bilobulado en el segmento medial del lóbulo medio de 14 mm (imagen 197). Nódulo sólido de 5 mm en el segmento anterior del lóbulo superior izquierdo (imagen 130). Nódulo de 7 mm en el segmento basal lateral del lóbulo inferior izquierdo (imagen 228). Pequeño nódulo de 3 mm lingular (imagen 152). No se observa derrame pleural. Superficie pleural lisa. Grandes vasos mediastínicos permeables y de calibre conservado. Corazón de tamaño normal. No se observa adenopatías mediastínicas. Linfonodos hiliares bilaterales levemente aumentados de tamaño hasta 10 mm a izquierda. Linfonodo cervical inferior derecho de 11 mm. Leve disminución de altura del cuerpo vertebral T12. No se observa lesiones óseas infiltrativas en el esqueleto torácico.
Impresión diagnóstica: Nódulos pulmonares bilaterales de naturaleza indeterminada. Algunos signos de edema intersticial. Adenopatías hiliares.